Descripción de hallazgos: Árbol tráqueo-bronquial principal permeable. Pulmones bien insuflados, sin imágenes de condensación. Nódulo sólido en el segmento basal posterior del lóbulo inferior izquierdo, de mayor tamaño que en examen previo del 18/01/14, actualmente mide 8 mm. No se observa derrame pleural. Grandes vasos mediastínicos de trayecto y calibre normales. No se observa linfonodos mediastínicos aumentados de tamaño. Corazón de tamaño normal. Catéter de quimioterapia izquierdo con lumen distal en vena cava superior.
Impresión: Nódulo sólido pulmonar izquierdo de mayor tamaño que en examen previo.